TC de tórax
Hallazgos: Examen técnicamente adecuado, con buena opacificación de la arteria pulmonar y sus ramas segmentarias. No se observan defectos de llene compatibles con trombos. Tronco de la arteria pulmonar de calibre normal, mide 26 mm. Cámaras cardiacas de tamaño normal. Grandes vasos mediastínicos de trayecto y calibre normal. Catéter PICC line derecho con el extremo distal en la vena cava superior. Reservorio de quimioterapia en la región pectoral izquierda con el extremo distal del catéter en el tronco venoso braquiocefálico izquierdo. No se observa linfonodos mediastínicos aumentados de tamaño. Superficies pleurales y pericardio sin alteraciones. Laminar derrame pleural izquierdo. Árbol tráqueo-bronquial principal permeable. Leve engrosamiento bronquial y tapones mucosos en los bronquios para los segmentos posterior del lóbulo superior derecho y basales posterior y medial del lóbulo inferior derecho. No se observan imágenes de condensación ni nódulos. Atelectasias subsegmentarias en lóbulos inferiores. Esqueleto torácico sin lesiones traumáticas ni destructivas. Sonda enteral cursando por el esófago, con el extremo distal en situación infradiafragmática.
Impresión: Examen sin evidencia de tromboembolia pulmonar.